Tomografía computada de tórax
Hallazgos: Vía aérea principal permeable. Enfisema pulmonar paraseptal leve. No se observa focos de condensación. Bandas atelectásicas en lóbulo medio y língula. Pequeño nódulo pulmonar subpleural de 3 mm en el segmento basal lateral del lóbulo inferior derecho (250), sin cambios. Ha disminuido de densidad la opacidad nodular peribroncovascular subsólida del segmento medial del lóbulo medio, mide 6 mm (162). Reservorio de quimioterapia pectoral derecho, con extremo de catéter en vena cava superior. Grandes vasos mediastínicos permeables y de calibre normal. Placas de ateroma parcialmente calcificadas parietales aórticas, algunas placas hipodensas de superficie irregular en la aorta descendente. Corazón de tamaño conservado. Aneurisma del septo interauricular, de aproximadamente 19 mm de profundidad. No se observa derrame pleural ni adenopatías. Sin lesiones óseas de carácter agresivo.
Impresión: Leve disminución de tamaño y densidad de la opacidad nodular del lóbulo medio. Pequeño nódulo del lóbulo inferior derecho sin cambios. Ateromatosis aórtica. Enfisema pulmonar.